Informe de TC de tórax
Descripción de hallazgos: Vía aérea principal permeable. Tubo traqueal con extremo a 50 mm de la carina. Persisten los focos de condensación nodulares de baja densidad en los lóbulos superiores, lóbulo medio y língula, de similar tamaño que en estudio previo, rodeados de un tenue halo en vidrio esmerilado. Han aparecido imágenes aéreas en el interior del foco nodular del segmento superior del lóbulo inferior izquierdo sugerentes de cavitación. Han disminuido las opacidades de vidrio esmerilado difusas visibles en estudio previo. Condensación y atelectasia parcial de los lóbulos inferiores. Derrame pleural bilateral moderado, de discreta menor cuantía que en estudio previo. Aorta torácica de calibre conservado. Leve aumento de calibre del tronco de la arteria pulmonar hasta 32 mm. Corazón de tamaño conservado. Linfonodos paracardíacos derechos de hasta 6 mm. Catéter venoso izquierdo con extremo en vena cava superior. Sonda enteral con extremo infradiafrafragmático. Aumento de la densidad del tejido adiposo subcutáneo tóraco abdominal, sugerente de edema.
Impresión: Focos de condensación nodulares múltiples, algunos de ellos cavitados sugerentes de infección fúngica. Derrame pleural bilateral moderado de menor cuantía que en estudio previo. Leve aumento de calibre del tronco de la arteria pulmonar.